Informe de TC de tórax

Descripción de hallazgos:
Árbol traqueo-bronquial principal permeable. Bronquiectasias cilíndricas y varicosas bilaterales (han aumentado de calibre). Múltiples imágenes quísticas pulmonares bilaterales de predominio basal, bilateral. Han aumentado de tamaño discretamente si se compara con primer examen del 22.03.2014. Vidrio esmerilado bilateral difuso, con algunas áreas de respeto parenquimatoso, sin cambios Atelectasias lineares en ambos lóbulos inferiores, sin cambios. Múltiples nódulos pulmonares bilaterales calcificados, el de mayor tamaño ubicado en el segmento basal posterior del lóbulo inferior derecho que mide 25 mm, sin cambios. Superficies pleurales y pericardio sin alteraciones. Corazón de tamaño normal. Grandes vasos mediastínicos de calibre y trayecto conservado. No se observa linfonodos mediastínicos aumentados de tamaño. Cambios post quirúrgicos (gastrectomia). Reservorio de quimioterapia suprapectoral izquierdo y catéter con su extremo distal en vena cava superior. Leve espondilosis dorsal. Esqueleto torácico sin lesiones traumáticas ni destructivas.

Impresión:
Discreta progesión de los quistes pulmonares y bronquiectasias. Múltiples nódulos pulmonares bilaterales calcificados sin cambios significativos.